INFORME DE TC DE TÓRAX

DESCRIPCIÓN DE HALLAZGOS:
Tubo traqueal de ubicación baja cuyo extremo distal se encuentra a 10 mm de la carina. Árbol tráqueo - bronquial permeable. Engrosamiento de las paredes bronquiales, de predominio hacia los lóbulos inferiores, con algunos tapones mucosos en bronquios segmentarios para el lóbulo inferior izquierdo. Tenues opacidades en vidrio esmerilado de disposición centrolobulillar en el lóbulo superior derecho, lóbulo medio y lóbulos inferiores. Opacidades de relleno alveolar bibasales. No se observa nódulos pulmonares sospechosos. Leve derrame pleural bilateral. Pericardio sin alteraciones. Corazón de tamaño aumentado, a expensas de la aurícula izquierda. Grandes vasos mediastínicos de trayecto y calibre conservados. Calcificaciones parietales marginales en el cayado aórtico y de vasos coronarios. Catéter venoso central yugular derecho, con su extremo distal en la confluencia yugulo-subclavia derecha. Linfonodos mediastínicos de hasta 10 mm. Sonda enteral con extremo distal a nivel del cuerpo gástrico. Fractura compresiva de cuerpo vertebral de L1, con un pequeño fragmento óseo anterior que impronta en la aorta descendente.

IMPRESIÓN:
Tubo traqueal en posición baja. Opacidades parcheadas centrolobulillares bilaterales y focos de relleno alveolar bibasales, de aspecto inflamatorio - infeccioso. Leve derrame pleural bilateral Cardiomegalia. Ateromatosis del cayado aórtico y de vasos coronarias. Fractura de L1.